Informe de TC de tórax
Hallazgos: Vía aérea principal permeable. No se observan focos de condensación ni nódulos pulmonares sospechosos. No se observa derrame pleural. Grandes vasos mediastínicos de calibre conservado. Corazón de tamaño normal. Calcificaciones en arterias coronarias. Linfonodos mediastínicos de tamaño normal. Pequeñas secuelas de fracturas costales antiguas anteriores derechas.
Impresión diagnóstica: Ateromatosis cálcica de arterias coronarias.